TOMOGRAFÍA COMPUTADA DE TÓRAX
HALLAZGOS: Se identifica una masa heterogénea con epicentro en el mediastino posterior y medio de 14 x 13 x 12 cm, que ejerce efecto de masa caracterizado por compresión de la aurícula izquierda, atelectasia de gran parte del LID y del LM, desplaza bronquios y vasos para el LID sin signos de infiltración o trombosis evidente. Esta masa también contacta la aorta y cava inferior, comprimiendo esta última, sin signos de trombosis ni infiltración. Árbol traqueo-bronquial principal permeable. Pulmones sin focos de condensación. Nódulo sólido de 6 mm en el LII (imagen 226). Leve-moderado derrame pleural derecho. Sin derrame pleural izquierdo ni pericárdico. Corazón de tamaño normal. Grandes vasos mediastínicos de trayecto y calibre normales. Ateromatosis de la aorta y sus ramas supraaórticas. Adenopatías hiliares derechas de hasta 14 mm, y linfonodos mediastínicos paratraqueales, paraesofágicos y cervical izquierdo de morfología redondeada, miden hasta 11 mm. Esqueleto torácico sin lesiones destructivas. Fracturas costales derechas antiguas.
IMPRESIÓN: Masa de aspecto neoplásico con epicentro en el mediastino posterior y medio, asociada a adenopatías hiliares derechas, mediastínicas y cervical izquierda. Nódulo en el LII, posiblemente de origen neoplásico. Atelectasia parcial del LID y LM. Derrame pleural derecho leve a moderado.